Tomografía computada de tórax

Hallazgos:
Árbol traqueo bronquial principal permeable. La raíz aórtica mide 2.8 cm a nivel del anillo, 4.7 cm a nivel de la porción sinusal y 3.6 cm en la unión sino-tubular. La aorta ascendente mide 4.4 cm , el istmo mide 3 cm , la aorta descendente proximal mide 4 cm y .la aorta descendente del tercio medio y distal mide 3 y 2,8 cm respectivamente. Abundantes placas ateromatosas calcificadas en el arco aórtico, alguna de ellas ulceradas. Cámaras cardíacas de tamaño normal. Insuflación pulmonar adecuada. Bandas densas de aspecto residual en los lóbulos inferiores, con algunas bronquiectasias por tracción en el lóbulo inferior izquierdo. Deformidad en cuña de la undécima vértebra dorsal por aplastamiento de su plataforma superior y muro anterior . En la glándula tiroides se observa un nódulo de 17 mm de diámetro en el lóbulo derecho y al menos tres nódulos en el lóbulo izquierdo, el mayor de ellos de aproximadamente 15 mm de diámetro. Nódulo en el istmo tiroídeo de aproximadamente 9 mm de diámetro.

Impresión diagnóstica:
Bocio multinodular. Ateromatosis cálcica aórtica. Dilatación de la aorta ascendente y aorta descendente proximal.